TC de tórax

Descripción de hallazgos:
Árbol traqueo-bronquial principal permeable. Nódulo subsólido de 7 mm en segmento apical del lóbulo superior derecho (imagen 55). Nódulo subpleural de 4 mm en segmenteo basal medial del lóbulo inferior derecho (imagen 170). Nódulo subsólido de 4 mm en el segmento apical del lóbulo superior izquierdo (imagen 50). Nódulo de 4 mm en el segmento basal lateral del lóbulo inferior izquierdo (imagen 224). Los nódulos descritos anteriormente no han tenido variación con respecto al estudio previo y no se observan nuevos nódulos pulmonares. No observo focos de condensación. Superficie pleural y pericardio sin alteraciones. Corazón de tamaño normal. Grandes vasos mediastínicos de trayecto y calibre normal. El tronco de la arteria pulmonar mide 28 mm. Esqueleto torácico sin lesiones destructivas. Espondilosis dorsal.

Impresión:
Nódulos pulmonares estables.